HALLAZGOS:
Se logra adecuado contraste a nivel de arteria pulmonar y ramas segmentarias. No se observan defectos de llenado sugerentes de trombos. Arteria pulmonar a nivel de la bifurcación de calibre normal, mide 26 mm. Cámaras cardiacas de tamaño normal, sin desviación de septo y con relación VD/VI menor a 1. Árbol tráqueo-bronquial principal permeable. Grandes vasos mediastínicos de trayecto y calibre normales. Pulmones hipoinsuflados, sin imágenes de condensación . Opacidades en vidrio esmerilado bilateral y de predominio superior que pudieran deberse a hipoinsuflación. Atelectasia de segmentos basales medial y posterior derecho y bandas atelectasicas bibasales No se observa derrame pleural. No se observa linfonodos mediastínicos aumentados de tamaño.

IMPRESIÓN:
Examen negativo para tromboembolismo pulmonar. Atelectasias bibasales.